TC de tórax

Hallazgos:
Vía aérea principal permeable, con tubo traqueal a 40 mm de carina. Sin secreciones. Aumento del derrame pleural bilateral que determina atelectasia parcial del lóbulo inferior derecho y total del lóbulo inferior izquierdo. Aumento de la densidad del vidrio esmerilado perihiliar, asociado a condensaciones bilaterales simétricas. No se identifica neumotórax. Grandes vasos mediastínicos permeables y de calibre conservado. Ateromatosis aórtica. En el territorio vascular pulmonar no se observan defectos de llene que sugieran trombos. Corazón aumentado de tamaño, con crecimiento de la aurícula izquierda. No se observa derrame pericárdico. Linfonodos mediastínicos menores de 10 mm Se ha retirado la sonda enteral. Catéter central derecho con extremo distal en vena cava superior. Resto del estudio sin cambios significativos.

Impresión:
Aumento del derrame pleural bilateral asociado a mayores signos de congestión pulmonar. Resto sin cambios.